HALLAZGOS: Lobectomía inferior derecha. No se observan imágenes de condensación. Persiste opacidad nodular de 5 mm, en el segmento apicoposterior del lóbulo superior izquierdo (imagen 5 mm) sin cambios respecto a examen previo. No han aparecido nódulos de aspecto sospechoso. No se observa derrame pleural ni pericárdico. Corazón de tamaño normal. No se grandes vasos mediastínicos de trayecto y calibre conservados. Ateromatosis aórtica. No se observan linfonodos mediastínicos media de 6 mm. Esqueleto torácico sin lesiones traumáticas ni infiltrativas. Leve espondilosis dorsal.
IMPRESIÓN DIAGNÓSTICA: Control cáncer pulmonar. Pequeña opacidad nodular en vidrio esmerilado en el lóbulo superior izquierdo, sin cambios.